TC de tórax

Hallazgos:
Árbol traqueo-bronquial principal permeable. Pulmones adecuadamente insuflados, sin imágenes de condensación. Opacidad en vidrio esmerilado asociado a imágenes en árbol en brote en segmento superior y basales del LII. Nódulo pulmonar de 4 mm en segmento lingular superior (imagen 135). Superficies pleurales sin alteraciones. Corazón de tamaño normal. Pericardio sin alteraciones. Grandes vasos mediastínicos de trayecto normales. Tronco de la arteria pulmonar mide 33 mm. No se observan linfonodos mediastínicos mayores a 10 mm. Fusión parcial de las dos primeras costillas izquierdas, con una articulación rudimentaria. Nódulo suprarrenal derecho de 12 mm, de naturaleza indeteminada.

Impresión:
Opacidad en vidrio esmerilado e imágenes en árbol en brote en LII compatibles con foco de bronquiolitis. Nódulo pulmonar de naturaleza indeterminada. Dilatación de tronco de la arteria pulmonar. Nódulo suprarrenal derecho. Se sugiere estudio dirigido con TC de abdomen y pelvis. Fusión de las dos primeras costillas a izquierda.